Tomografía computada de tórax

Hallazgos:
Árbol traqueo bronquial principal permeable. Pequeñas bronquiectasias por tracción en lóbulo inferior derecho con engrosamiento del intersticio interlobulillar y tenues opacidades en vidrio esmerilado, predominantemente perihiliares aparentemente en porciones declive, algo mayor a derecha. Se observan algunos nódulos calcificados, el mayor de ellos de 5 mm en el segmento medial del lóbulo inferior derecho. Pequeñas bandas atelectásicas en ambas bases pulmonares. Superficie pleural sin alteraciones. Clips quirúrgicos de cirugía de revascularización miocárdica en mediastino. Corazón aumentado de tamaño a expensas del ventrículo derecho. Aorta de calibre y trayecto normal, con placas complejas parietales en arco aórtico y porción descendente, y en origen de la arteria subclavia izquierda. Ulcera en el cayado que determina leve dilatación (34 mm) Tronco de la arteria pulmonar aumentada de calibre, mide 32 mm. No se observa linfonodos mediastínicos mayores de 10 mm. Esqueleto torácico sin lesiones traumáticas actuales ni destructivas evidentes. Suturas metálicas de esternotomía en línea media, continuas, indemnes.

Impresión diagnóstica:
Sin hallazgos sugerentes de neumonia. Leve engrosamiento intersticial y opacidades tenues en vidrio esmerilado basales. Cardiomegalia. Ateromatosis aórtica y coronaria con placas complejas. Ulcera en el cayado y leve dilatación.